Informe de TC de tórax

Descripción de hallazgos:
Árbol traqueo-bronquial principal permeable. No se observan focos de condensación ni nódulos sospechosos. No se observa engrosamiento ni derrame pleural. Tampoco hay neumotórax. Corazón de tamaño normal. No se observa engrosamiento ni derrame pericárdico. Grandes vasos mediastínicos de trayecto y calibre conservados, sin identificarse engrosamiento de sus paredes. No se observan adenopatías hiliares ni mediastínicas. Esqueleto torácico sin evidencia lesión ósea traumática ni destructiva.

Impresión:
Examen sin hallazgos patológicos. En particular, no hay imágenes sugerentes de vasculitis de grandes vasos en el tórax.